TC de tórax
Hallazgos: Árbol tráqueo-bronquial principal permeable. Engrosamiento bronquial en los lóbulos inferiores, particularmente a izquierda. Opacidades reticulares lineales periféricas en el lóbulo inferior izquierdo con algunas bronquiolectasias, leve vidrio esmerilado y algunas imágenes quísticas periféricas y que se asocia a imágenes de enfisema. En el resto del parénquima no se observa un patrón intersticial o imágenes de condensación. Se identifican dos nódulos pulmonares sólidos de bordes bien definidos y contornos lisos, ambos ubicados en el lóbulo inferior izquierdo, miden 6 mm. y otro de 4 mm. (imagen 210 y 208) respectivamente. Superficies pleurales sin alteraciones. No se observa derrame pleural. Corazón de tamaño normal. Pericardio fino. Grandes vasos mediastínicos de trayecto y calibre conservados. Tenue calcificación a nivel del arco aórtico. No se observan linfonodos mediastínicos aumentados de tamaño. Imagen esclerótica a nivel del cuarto arco costal izquierdo. No se observan lesiones óseas traumáticas ni infiltrativas.
Impresión: Nódulos pulmonares izquierdos de aspecto indeterminado. Signos inflamatorios bronquiales y cambios fibroso-residuales en el lóbulo inferior izquierdo.